TC DE TÓRAX
HALLAZGOS: Aorta torácica permeable, sin signos de hematoma intramural ni flap de disección. Prótesis de aorta ascendente, la que no muestra variaciones de morfología ni calibre respecto a exámenes previos. No se observan alteraciones periprotésicas. Las medidas de la raíz de la aorta son las siguientes (en mm): - Plano valvular: 18 x 23. - Región sinusal: 26 x 28 x 29. - Unión sino tubular: 25 x 23. - Prótesis aorta ascendente: 31 x 31. Placas ateromatosas parcialmente calcificadas parietales aórticas y en ramas principales. Orígenes de los troncos supraaórticos, tronco celíaco, arteria mesentérica superior y arterias renales permeables. Las arterias coronarias nacen normalmente de los senos de Valsalva, permeables. Cámaras cardíacas de tamaño normal. No se observa derrame pericárdico. Tronco arterial pulmonar de calibre normal. Linfonodos mediastínicos de tamaño normal. No se observa adenopatías hiliares ni axilares. No se observa derrame pleural. Leve enfisema pulmonar paraseptal y centrolobulillar bilateral. No se observa focos de condensación ni nódulos pulmonares sospechosos. Persisten algunas densidades nodulares centrolobulillares en lóbulos superiores. Esqueleto torácico sin lesiones infiltrativas. Hernias diafragmáticas posteriores bilaterales, con contenido adiposo., con vía aérea principal permeable. Alambres de esternotomía continuos.
IMPRESIÓN DIAGNÓSTICA: Control de prótesis de aorta ascendente. Examen sin variaciones significativas respecto a estudio previos.